Hallazgos:
Sepsis foco no precisado, sospecha de absceso renal, enfermedad renal crónica etapa 4, diabetes mellitus. Hallazgos. Examen limitado por adquisición en espiración. Vía aérea principal permeable, con secreciones en la carina. Atelectasia parcial de los lóbulos inferiores. Derrame pleural leve a izquierda y moderado a derecha, sin signos de complicación. Vidrio esmerilado perihiliar asociado engrosamiento septal liso bilateral. No se observa focos de condensación ni neumotórax. Tiroides aumentada de tamaño, con pequeños nódulos hipodensos bilaterales. Grandes vasos mediastínicos de calibre conservado. Vena cava superior izquierda persistente drenando a seno coronario, como variante anatómica. No se observa vena innominada. Calcificación parietales aórticas y en troncos supraaórticos. Corazón de tamaño normal. Calcificaciones coronarias. No se observa derrame pericárdico. Pequeña hernia hiatal por deslizamiento. No se detectan adenopatías. Sin lesiones óseas de carácter agresivo. Nódulo ovalado bien delimitado de densidad adiposa de 20 mm en los músculos de la región escapular izquierda, posiblemente lipoma.

Impresión:
Derrame pleural bilateral mayor a derecha. Signos de edema pulmonar. Ateromatosis aortocoronaria. Vena cava superior izquierda persistente. Bocio nodular.